TC de tórax

Descripción de hallazgos:
Discreto enfisema pulmonar en las regiones superiores. Existe densidad en vidrio esmerilado en el aspecto posterior a nivel subpleural de ambos lóbulos inferiores, asociado a algunas imágenes quísticas de pared fina subpleurales. No se identifican focos de condensación. No se observa derrame pleural ni neumotórax. Corazón de tamaño normal. Aorta de trayecto y calibre habitual. No identifico adenopatías mediastínicas. Línea venosa ingresando por vía subclavia derecha con su extremo distal en la vena cava superior. Sonda enteral con su extremo distal a nivel del cuerpo gástrico.

Impresión:
Áreas de vidrio esmerilado en ambas bases pulmonares, hallazgo más probablemente dado por fenómenos hipoventilatorios. Discreto enfisema pulmonar.